TOMOGRAFÍA COMPUTADA DE TÓRAX

HALLAZGOS:
Mínimo neumotórax derecho con drenaje a través de tubo pleural in situ. Traquea y bronquios principales permeables. Pulmones poco insuflados. Persiste foco de consolidación de segmento lateral del lóbulo medio, segmento superior del lóbulo inferior derecho y condenación atelectásica de segmentos basales de ambos lóbulos inferiores, sin variación significativa al comparar con estudio del día de ayer. Persiste también la opacidad pulmonar bien delimitada del lóbulo inferior derecho, y un nódulo pulmonar de 6 mm en lóbulo inferior derecho, y dos nódulos de 4 y 6 mm en lóbulo superior izquierdo. Sonda enteral por esófago torácico con extremo distal dirigido a nivel gástrico. Persiste gran aumento de volumen de partes blandas en región retropectoral en la región infraclavicular derecha. Escaso derrame pleural bilateral sin variación significativa.

IMPRESIÓN:
Disminución del neumotórax derecho. Resto del estudio sin variación significativa.